Tomografía computada de tórax
Hallazgos: Preoperatorio insuficiencia mitral severa. Hallazgos. Vía aérea principal permeable. Pulmones sin focos de condensación ni nódulos de carácter sospechoso. No se observa derrame pleural ni nódulos pleurales. Grandes vasos mediastínicos de calibre conservado. Calcificaciones parietales aórticas y en el origen de troncos supraaórticos. No se observa calcificaciones de la aorta ascendente. Corazón aumentado tamaño a expensas de la aurícula izquierda. Calcificaciones coronarias y del anillo mitral. No se observaron adenopatías. Sin lesiones óseas de carácter agresivo. Distancia mínima de la tabla interna del esternón al pericardio de 2 mm. Cálculo calcificado en el lumen vesicular.
Impresión: Dilatación de aurícula izquierda. Ateromatosis aortocoronaria. Colelitiasis.